Informe de TC de tórax
Antecedentes: Obs neumonía.
Hallazgos: Árbol traqueobronquial principal permeable. Pequeñas focos en vidrio esmerilado en el segmento posterior del LSD, en el segmento ápicoposterior del LSI y en los segmentos basales de ambos lóbulos inferiores. No se observan nódulos sospechosos. Finas bandas atelectásicas en el lóbulo medio, língula y LII. No se observa derrame pleural ni neumotórax. Corazón de tamaño normal, sin derrame pericárdico. Grandes vasos mediastínicos de calibre normal. El tronco de la arteria pulmonar mide 25 mm. Ateromatosis cálcica del arco aórtico. Linfonodos paratraqueales inferiores, subcarinales, hiliares izquierdos, paraesofágicos y retrocrurales, de no más de 7 mm. No se observan adenopatías mediastínicas. No se identifican lesiones óseas de aspecto agresivo. Esteatosis hepática.
Impresión: Hallazgos imagenológicos inespecíficos de neumonía COVID 19 por lo que se debe incluir este y otros diagnósticos diferenciales. Ateromatosis aórtica. Esteatosis hepática.